Tomografía computada de tórax
Hallazgos: Árbol traqueo-bronquial principal permeable. Atelectasias subsegmentarias bibasales. Pulmones hipoinsuflados. No se observan imágenes imágenes de condensación ni nódulos sospechosos. Pequeño foco de enfisema centrolobulillar en el segmento anterior del lóbulo inferior derecho. Superficies pleurales y pericardio sin alteraciones. Corazón de tamaño normal. Grandes vasos mediastínicos de trayecto y calibre normales. La arteria pulmonar mide 26 mm. Ateromatosis aorto-coronaria y de vasos supraaórticos. Calcificaciones en plano valvular mitral. Adenopatía aorto-pulmonar de hasta 13 mm, de aspecto inespecífico.
Impresión diagnóstica: Pequeño foco de enfisema centrolobulillar. Adenopatía aorto-pulmonar de aspecto inespecífico. Ateromatosis aorto-coronaria y de vasos supraaórticos.